TC de tórax

Descripción de hallazgos:
Examen técnicamente adecuado, con buena opacificación de la arteria pulmonar y sus ramas. No se observa defectos de llene en el árbol arterial pulmonar compatibles con trombos. Tronco de la arteria pulmonar de 24 mm de diámetro. Cámaras cardiacas de tamaño conservado, con relación VD/VI < 1. Aumento de grosor de las paredes del VI. Calcificaciones coronarias. Restantes vasos mediastínicos sin alteraciones. Ateromatosis aórtica. No se observa linfonodos mediastínicos aumentados de tamaño. Leve derrame pleural bilateral. Tubo traqueal bien situado. Vía aérea central permeable. Bronquio traqueal para el segmento anterior del LSD. Engrosamiento del intersticio septal y axial bilateral difuso, asociado a vidrio esmerilado y focos de relleno alveolar perihiliares, de predominio en segmentos posteriores de ambos lóbulos superiores. Esqueleto torácico sin lesiones.

Impresión:
Examen sin evidencias de tromboembolismo pulmonar. Signos de edema pulmonar. Leve derrame pleural bilateral. Ateromatosis aórtica y coronaria. Hipertrofia ventricular izquierda.